TC de tórax
Hallazgos: Se obtiene contraste adecuado de la arteria pulmonar y sus ramas. El tronco de la arteria pulmonar de calibre normal (2.5 cm de diámetro.) No identifico defectos de llene sugerentes de trombo. En los segmentos basales anterior y lateral del lóbulo inferior izquierdo se observa atelectasia redonda asociado a derrame pleural de escasa cuantía y engrosamiento pleural; se observan adenopatías de la pared torácica Adenopatía hiliar derecha de 17 mm y linfonodos de hasta 9,5 mm en la pared torácica que impresionan estar en relación con engrosamiento pleural. Nódulo pulmonar ovalado de 6 mm en el segmento lateral del lóbulo medio derecho de aspecto indeterminado. Árbol traqueo bronquial principal permeable. Aorta de calibre normal con múltiples calcificaciones parietales. En el lóbulo izquierdo de la tiroides se observa una lesión hipodensa de 13,5 mm de diámetro.
Impresión diagnóstica: Examen negativo para tromboembolismo pulmonar. Atelectasia redonda derecha asociada a derrame pleural leve y engrosamiento pleural que se sugiere estudio con biopsia pleural. Nódulo pulmonar derecho de aspecto indeterminado. Lesión hipodensa tiroídea que se sugiere estudio dirigido con ecografía tiroidea.